Informe de TC de tórax

Hallazgos:
Examen técnicamente limitado por artefacto de movimiento, principalmente en las bases pulmonares. En estas condiciones, se aprecia un arbol tráqueo-bronquial principal permeable. No se observan imágenes de condensación ni nódulos sospechosos. Trazas de enfisema centroacinar. Atelectasias subsegmentarias en el lóbulo inferior izquierdo. Leve derrame pleural derecho. Corazón aumentado de tamaño, a expensas del ventrículo izquierdo. Ateromatosis cálcica coronaria. Marcapaso epicárdico bien situado. Dilatación del tronco de la arteria pulmonar, mide 34 mm a nivel de la bifurcación. Endoprótesis en el arco aórtico y aorta descendente proximal. Ateromatosis cálcica aórtica y de vasos supraaórticos. Vasos supraaorticos permeables Disminución de calibre del tronco venoso braquiocefálico, de las venas yugular y subclavia derechas a nivel de su confluencia, con presencia de colaterales torácicas. No hay representación de la vena yugular izquierda. Vena cava superior y subclavia izquierda permeables. No se observa linfonodos mediastínicos aumentados de tamaño. No se observan lesiones de carácter agresivo en el esqueleto torácico. Fractura antigua del tercio superior del esternón. Cambios degenerativos de la columna dorsal.

Impresión:
Signos de trombosis crónica de las venas yugulares, subclavia derecha y ambos troncos braquioefálicos. Derrame pleural derecho leve. Cardiomegalia. Dilatación del tronco de la arteria pulmonar. Ateromatosis cálcica aórtica, coronaria y de vasos supraaorticos.